TOMOGRAFÍA COMPUTADA DE TÓRAX

HALLAZGOS:
Árbol tráqueo-bronquial principal permeable. Grandes vasos mediastínicos de trayecto y calibre normal. Se observa áreas en vidrio esmerilado parchadas principalmente hacia la periferia y que aumenta progresivamente hacia los lóbulos inferiores, en algunas zonas asociado a nodulos centrolobulillares y densidades irregulares perifericas. Escasas placas pleurales engrosadasl.No se observa derrame. No se observa linfonodos mediastínicos aumentados de tamaño. Corazón de tamaño normal. Leve distension del esófago en su tercio medio.

IMPRESIÓN:
Enfermedad pulmonar intersticial, de caracter inespecifico. Considerar neumonitis por hipersensiblidad, colagenopatía.